Tomografía computada de tórax
Descripción de hallazgos: Vía aérea principal permeable. Grandes vasos mediastínicos de trayecto y calibre normales. No se observa linfonodos mediastínicos aumentados de tamaño. Ha aumentado el tejido tímico en mediastino anterior Nódulo sólido de 5 m en la lingula, sin cambios. Hernia hiatal. Corazón de tamaño normal.
Impresión diagnóstica: Nódulo pulmonar sólido de naturaleza indeterminada estable en tamaño. Hallazgos compatibles con hiperplasia tímica. De estimarse necesario caracterizar con RM